Hallazgos: Árbol traqueo-bronquial principal permeable. Pulmones parcialmente insuflados, con finas reticulaciones en las regiones posteriores que pueden corresponder a fenómenos hipoventilatorios. No se observa condensación ni nódulos pulmonares mayores a 2 mm. Enfisema paraseptal en ambos ápices. Superficies pleurales sin alteraciones. Corazón de tamaño normal. No hay evidencias de derrame pericárdico. Grandes vasos mediastínicos de trayecto y calibre normales. El tronco de la arteria pulmonar mide 24 mm, la aorta ascendente 30 mm y la aorta descendente 24 mm. Calcificaciones parietales en el arco aórtico. No se observa linfonodos mediastínicos aumentados de tamaño. En ventana ósea no se observan lesiones torácicas destructivas.
Impresión: Leve enfisema pulmonar. Ateromatosis calcificada del arco aórtico.